TC de tórax

Hallazgos:
Vía aérea principal permeable. Atelectasia del lóbulo inferior derecho. Bandas atelectásicas en lóbulo medio y en lóbulo inferior izquierdo. Moderado hidroneumotórax derecho con múltiples lóculos y algunos tabiques visualizados, asociado a aparente engrosamiento de la pleura parietal en este estudio no contrastado. No se oibservan nódulos pulmonares mayores a 3 mm. Derrame pleural laminar izquierdo. Grandes vasos mediastínicos de trayecto y calibre conservado. Aorta elongada con placas de ateroma parcialmente calcificada Corazón de tamaño normal. No se observa derrame pericárdico significativo. No se observan linfonodos mediastínicos aumentados de tamaño. En cortes abdominales se observa leve ascitis y cambios post quirúrgicos de nefrostomía percutánea derecha.

Impresión:
Moderado hidroneumotórax loculado a derecha y derrame pleural laminar izquierdo, asociado a cambios post quirúrgicos de nefrostomía percutánea derecha. Atelectasia del lóbulo inferior derecho y bandas atelectásicas en lóbulo medio e inferior izquierdo. Ateromatosis aorto-corononaria. Leve derrame pericárdico.